Hallazgos: Persisten de similar distribución y tamaño los focos de condensación multifocales bilaterales, algunos de los cuales mantienen las cavitaciones conocidas. No se han agregado nuevos focos de condensación. Persisten los nódulos de morfología triangular compatibles con linfonodos intraparenquimatosos. También se observa de similar cuantía el derrame pleural bilateral y la colección paracardíaca antero superior. El resto del estudio no ofrece nuevos hallazgos relevantes que consignar.